TC de tórax

Hallazgos:
Árbol tráqueo-bronquial principal permeable. Grandes vasos mediastínicos de trayecto y calibre normal. Calcificaciones parietales en la raíz aórtica, cayado y aorta descendente. Calcificación aislada en la porción tubular de la aorta ascendente. Calcificaciones en arterias coronarias. Pulmones sin imágenes de condensación ni nódulos. Pequeños quistes enfisematosos en el lóbulo medio. Atelectasias subsegmentarias bibasales posteriores. No se observa derrame pleural. No se observa linfonodos mediastínicos aumentados de tamaño. Corazón de tamaño normal. No se observan lesiones óseas destructivas.

Impresión diagnóstica:
Ateromatosis cálcica coronaria y aórtica según lo descrito. Atelectasias subsegmentarias basales bilaterales.